DESCRIPCIÓN DE HALLAZGOS:
Secreciones bronquiales. Pulmones adecuadamente insuflados, sin imágenes de condensación ni nódulos. Opacidades reticulares y en vidrio esmerilado periféricos, de predominio basal, asociado a bronquiectasias por tracción, principalmente en las bases. No se observa panalización. Superficies pleurales sin alteraciones. Corazón aumentado de tamaño. Pericardio sin alteraciones. Grandes vasos mediastínicos de trayecto conservado. Calcificaciones parietales aórticas y en arterias coronarias. Linfonodos mediastínicos de tamaño normal. Fracturas costales múltiples derechas antiguas.

IMPRESIÓN DIAGNÓSTICA:
Enfermedad pulmonar intersticial secundaria a colagenopatía. Aterosclerosis aórtica y coronaria.